TC de tórax

Hallazgos:
La arteria pulmonar alcanza adecuada opacificación, de calibre conservado, no identificándose defectos de llene endoluminales. La relación ventrículo derecho-ventrículo izquierdo es menor a uno. Arteria subclavia derecha aberrante, con dilatación aneurismática en su origen, donde alcanza un diámetro de aproximadamente 2,3 cm., con un trombo mural o placa ateromatosa de 8 mm de espesor. No se identifican linfonodos mediastínicos aumentados de tamaño. Los campos pulmonares se observan adecuadamente insuflados, no se identifican imágenes sugerentes de condensaciones ni de nódulos en ellos. No observo signos de derrame pleural ni de neumotórax. Arbol traqueobronquial permeable de calibre normal.

Impresión:
Examen negativo para TEP. Arteria subclavia derecha aberrante.